INFORME DE TC DE TÓRAX

HALLAZGOS:
Tráquea y bronquios principales permeables y de calibre conservado. Pequeño traqueocele derecho. No se observan focos de condensación ni masas pulmonares. Granuloma calcificado en el lóbulo inferior izquierdo. Superficies pleurales normales. Grandes vasos de configuración y calibre conservado. Ateromatosis aórtica. Corazón de tamaño normal. No se observan linfonodos hiliares o mediastínicos aumentados de tamaño. Glándulas suprarrenales normales.

IMPRESIÓN:
Examen sin hallazgos sugerentes de una neoplasia pulmonar. Ateromatosis aórtica.